Informe de TC de tórax

Hallazgos:
Árbol traqueo-bronquial principal permeable. Pulmones sin imágenes de condensación, nódulos pulmonares del segmento apico-posterior del LSI de 2 mm y del segmento medial del LM de 4 mm sin cambios con examen previo. No han aparecido nuevos nódulos mayores de 5 mm. Superficies pleurales y pericardio sin alteraciones. Corazón de tamaño normal. No se observan linfonodos mediastínicos mayores de 10 mm. Ateromatosis de la aorta, coronarias y de los troncos supraaórticos. Espondilosis dorsal multisegmentaria, esqueleto torácico sin lesiones infiltrativas.

Impresión:
Ateromatosis cálcica aorto-coronaria y de los vasos supraaórticos. Nódulos pulmonares benignos, estables.